TC DE TÓRAX
DESCRIPCIÓN DE HALLAZGOS: Examen con adecuada opacificación de la arteria pulmonar y sus ramas, no identificándose defectos de llene compatibles con trombos. Corazón levemente aumentado de tamaño, con relación VD/VI < 1. Ateromatosis coronaria. No se observa derrame pericárdico. Grandes vasos mediastínicos permeables, de calibre normal. Tronco de la arteria pulmonar de 29 mm de diámetro. Ateromatosis aórtica, con placas ulceradas en el arco y en la porción descendente, y de vasos supraaórticos. Adenopatías aortopulmonar, paratraqueal inferior izquierda e hiliares derechas de hasta 16 mm. No se identifica derrame pleural. Vía aérea principal permeable, con secreciones traqueales. Opacidades reticulares, bronquiectasias y bronquiolectasias bilaterales, de distribución predominantemente periférica y predominio basal y posterior. Se asocia a focos de condensación y vidrio esmerilado bilaterales, peribroncovasculares y periféricos, algunos de morfología redondeada, que comprometen todos los lóbulos pulmonares, con predominio en las regiones basales. Leve enfisema paraseptal y trazas de enfisema centroacinar. No se aprecian lesiones óseas de carácter agresivo.
IMPRESIÓN: Enfermedad pulmonar intersticial difusa fibrosante, asociado a focos de vidrio esmerilado y condensación, que pueden tener un origen infeccioso. Considerar neumonía por COVID-19. Leve enfisema pulmonar. Cardiomegalia leve. Adenopatías mediastínicas e hiliares derechas. Ateromatosis aortocoronaria y de vasos supraaórticos.